Informe de TC de tórax

Hallazgos:
Tráquea y bronquios fuentes permeables. Bronquiectasias quísticas en el segmento apicoposterior del lóbulo superior izquierdo. Opacidades en vidrio esmerilado y áreas de relleno alveolar bilaterales, de predominio peribroncovascular. Opacidad nodular focal de aproximadamente 15 mm en el segmento apical del lóbulo superior derecho. Engrosamiento del intersticio axial bilateral y de algunos septos, especialmente en los lóbulos inferiores. Patrón de atenuación en mosaico en el lóbulo superior izquierdo, con menor número de estructuras vasculares en las áreas pulmonares de menor densidad, las que se acentúan en espiración. Fenómenos atelectásicos en los lóbulos inferiores. Derrame pleural laminar derecho. Aorta torácica de calibre conservado, con finas calcificaciones parietales en aorta ascendente. Tronco de la arteria pulmonar de calibre conservado. Corazón de tamaño normal, con extensas calcificaciones en arterias coronarias. Linfonodos mediastínicos prevasculares, paratraqueales bilaterales superiores e inferiores y subcarinales de hasta 22 mm. Nódulos tiroideos bilaterales parcialmente calcificados.

Impresión:
Algunos signos de edema intersticial pulmonar. Opacidad nodular focal del lóbulo superior derecho de naturaleza indeterminada. Áreas de relleno alveolar en lóbulo medio y lóbulos inferiores. Bronquiectasias y signos de bronquiolitis constrictiva en lóbulo superior izquierdo. Adenopatías mediastínicas. Ateromatosis cálcica de arterias coronarias y aórtica leve. Bocio nodular.